Antecedentes:
Síndrome consuntivo en estudio. Enfermedad por IgG4. Síndrome de Evans.

Hallazgos:
Tráquea y bronquios permeables. Parénquima pulmonar sin focos de condensación o nódulos mayores de 5 mm. Superficies pleurales normales. Aorta torácica y arteria pulmonar de calibre conservado. Corazón de tamaño normal. Linfonodos hiliares y mediastínicos sin alteraciones. Estructura ósea sin lesiones destructivas o infiltrativas.

Impresión diagnóstica:
Examen sin hallazgos significativos.